Tomografía computada de tórax
Hallazgos: Se obtiene contraste adecuado de la arteria pulmonar y sus ramas. No se observa artefactos de movimiento. Arteria pulmonar de calibre normal a nivel de su tronco principal., Se observan múltiples defectos de llene endoluminales ubicados específicamente en las ramas para segmento anterior del lóbulo superior izquierdo, interlobar izquierda extendiendose a algunas ramas segmentarias basales, interlobar derecha, rama del lobulo medio y los segmentos basal lateral y posterior derecho principalmente. Corazón de tamaño normal con relación ventrículo derecho-ventrículo izquierdo mayor de 1 . Los pulmones se observan adecuadamente insuflados y expandidos, no evidenciándose áreas sugerentes de condensaciones ni nódulos. Areas de hipoventilación en ambas bases, mayor a derecha. No se observan signos de neumotórax ni de derrame pleural. Arbol traqueobronquial permeable, de calibre conservado. Vía venosa central ingresando por vena subclavia izquierda y su extremo distal ubicado a nivel de vena cava superior. No observo linfonodos mediastínicos aumentados de tamaño. Imagen sugerente de linfonodos calcificados a nivel infracarinal. Aorta ascendente a nivel del cayado y descendente, de calibre normal, permeable. Vasos supraaórticos de configuración habitual.
Impresión: Tromboembolismo pulmonar segmentario y subsegmentario bilateral. Signo sugerente de sobrecarga de VD.